INFORME DE TC DE TÓRAX
HALLAZGOS: Tráquea y bronquios principales permeables. Persiste nódulo subsólido en vidrio esmerilado de 15 mm apical derecho, sin variaciones significativas. También persiste de similar tamaño la opacidad focal solida en el segmento posterior del LSD, de 10 mm. No han aparecido nódulos pulmonares mayores de 5 mm ni áreas de consolidación. Leve disminución de la cuantía del derrame pleural izquierdo, actualmente moderado, sin signos de loculación. Determina atelectasia parcial del LSI y de casi la totalidad del lóbulo inferior izquierdo. La pleura a izquierda está engrosada en forma lisa y difusa, con leve realce con el medio de contraste. Leve derrame pleural derecho, no presente en estudio previo. No se identifica linfonodos mediastinicos ni hiliares mayores de 10 mm. Pequeña adenopatía en cadena mamaria interna izquierda, de 5 mm sin cambios. Grandes vasos mediastínicos permeables y de calibre conservado. Placas de ateroma hipodensas parietales aórticas y en troncos supraaórticos. Corazón de tamaño normal, no se observa derrame pericárdico. Múltiples imágenes óseas líticas y blásticas distribuidas en los cuerpos, elementos posteriores de las vertebras dorsales y en el tercer arco costal izquierdo, sin variaciones. Espondilosis dorsal. Drenaje multipropósito con extremo distal en espacio pleural basal izquierdo. En imágenes visibles de abdomen destaca la presencia de líquido libre perihepático y en gotera parietocólica derecha. Sobredistensión vesicular y colecistolitiasis.
IMPRESIÓN DIAGNÓSTICA: Leve disminución del derrame pleural izquierdo, actualmente moderado, con características de exudado, sin signos de loculación. Leve derrame pleural derecho, no visible en examen previo. Nódulos pulmonares derechos, de aspecto indeterminado. Imprescindible controlar. Lesiones óseas multisegmentarias de aspecto infiltrativo cuyo origen no es evidente en este estudio. Pequeña adenopatía mamaria interna izquierda, inespecífica. Leve ascitis. Colecistolitiasis.